Descripción de hallazgos:
Árbol traqueobronquial principal permeable. Enfisema paraseptal de predominio LSD, en el segmento posterior se aprecia imagen en vidrio esmerilado que se acompaña de bronquiectasias por tracción en este segmento. Otras imágenes en vidrio esmerilado basales derechas. Hernia de Bochdalek derecha. Corazón de tamaño normal. Pericardio sin alteraciones. Grandes vasos mediastínicos de trayecto y calibre normales. Como variante anatómica se aprecia origen común de la carótida común izquierda y del tronco braquiocefálico. Adenopatía perihiliar derecha de 11 mm. No se aprecia lesiones óseas traumáticas ni destructivas.

Impresión:
Opacidades en vidrio esmerilado en segmento posterior del lóbulo superior derecho que posiblemente corresponde a hemorragia alveolar, dentro de otras opciones diagnósticas, asociado a bronquiectasias en el mismo segmento. Adenopatía perihiliar derecha. Enfisema paraseptal del LSD Hernia costales derecha.